TC DE TÓRAX
HALLAZGOS: Árbol traqueo bronquial principal permeable. Bronquiectasias cilíndricas en lóbulo medio y língula, con impactación mucosa. Opacidades lineales subpleurales en lóbulo inferior izquierdo y lóbulo superior izquierdo. No se observa nódulos pulmonares sospechosos. En el mediastino no se encontró adenopatías. Dilatación difusa del esófago torácico, con engrosamiento parietal concéntrico de sus 3 cm distales. No observo derrame pleural. No observo neumotórax. Silueta cardíaca de tamaño normal. No hay derrame pleural ni pericárdico.
IMPRESIÓN DIAGNÓSTICA: Engrosamiento del esófago distal. Bronquiectasias de lóbulo medio y língula, que pudieran reflejar infección crónica por mico-bacterio atípico, correlacionar con antecedentes clínicos.